TC de tórax
Hallazgos: Árbol tráqueo-bronquial principal permeable. Grandes vasos mediastínicos de trayecto y calibre normal. Ateromatosis calcica en cayado aórtico. Pulmones bien insuflados, sin sombras de condensación. Nódulo de 3 mm en relaciona la cisura menor. Nódulo de 4.2 mm en el segmento anterior del lóbulo inferior derecho. Nódulo de 2 mm en el segmento lateral del lóbulo inferior derecho. Nódulo de 3 mm paracisural superior izquierdo. Nódulo de 3 mm en el segmento apicoposterior del lóbulo superior izquierdo. Nódulo de 1 mm en el segmento anterior del lóbulo superior izquierdo Nódulo de 2 mm en el segmento posterior del lóbulo inferior izquierdo. Todos los nodulos visibles permanecen estables. Banda atelectasica basal izquierda. No se observa derrame pleural ni neumotórax No se observa linfonodos mediastínicos aumentados de tamaño. Corazón de tamaño normal.
Impresión: Nódulos pulmonares bilaterales estables, se sugiere control con TAC de baja dosis en 18 o 24 meses.